HALLAZGOS:
Examen técnicamente adecuado, se logra adecuada opacificación del tronco arterial pulmonar. No se observan defectos de llene en el árbol arterial pulmonar compatibles con trombos. Tronco de la arteria pulmonar de 26 mm de diámetro. Cámaras cardíacasde tamaño normal, con relación VD/VI menor de1. Aorta de calibre normal en todos sus segmentos torácicos. Superficies pleurales y pericardio sin alteraciones. Árbol traqueobronquial principal permeable. Parénquima pulmonar sin imágenes de condensación ni nódulos sospechosos. Banda atelectásica basal izquierda. No se observa linfonodos mediastínicos aumentados de tamaño. No se identifican lesiones óseas traumáticas ni destructivas evidentes. Leves cambios degenerativos de la columna dorsal. Glándula tiroides aumentada de tamaño.

IMPRESIÓN DIAGNÓSTICA:
Examen sin evidencias de tromboembolismo pulmonar.